TC de tórax

Hallazgos:
Examen técnicamente adecuado, con buena opacificación de la arteria pulmonar y sus ramas. No se observan defectos de llene en el árbol arterial pulmonar compatibles con trombos. Tronco de la arteria pulmonar de 21 mm de diámetro. Cámaras cardiacas de tamaño conservado, con relación VD/VI < 1. Grandes vasos mediastínicos sin alteraciones. No se observan linfonodos mediastínicos aumentados de tamaño. Superficies pleurales y pericardio sin alteraciones. Árbol traqueo-bronquial principal permeable. Pulmones adecuadamente insuflados, sin imágenes de condensación. Nódulo pulmonar basal posterior izquierdo del lóbulo inferior, de 3 mm. Esqueleto torácico sin lesiones traumáticas ni infiltrativas evidentes. Tiroides aumentada de tamaño con imágenes nodulares bilaterales de hasta 20 mm.

Impresión:
Examen sin evidencias de tromboembolismo pulmonar. Nódulo pulmonar del lóbulo inferior izquierdo, indeterminado. Nódulos tiroideos bilaterales, de ser clínicamente necesario caracterizar con ecografía.